Descripción de hallazgos:
Vía aérea principal permeable. Bronquiectasias quísticas y cilíndricas escasas en lóbulos superiores y lóbulos inferiores. Área multiquística subpleural en el segmento basal anterior del lóbulo inferior derecho, que presenta una opacidad focal sólida asociada de 17 mm. Foco de vidrio esmerilado periférico en el segmento superior del lóbulo inferior izquierdo. Pequeños nódulos pulmonares bilaterales de distribución aleatoria, distintos tamaños, que varían entre 2 y 7 mm (imagen 225). No se observa derrame pleural. Grandes vasos mediastínicos permeables y de calibre normal, con placas de ateroma parcialmente calcificadas aórticas, en la aorta descendente varias ulceradas. Aneurisma de la aorta abdominal infrarrenal descrita en tomografía abdominal reciente. Corazón de tamaño normal, no se observa derrame pericárdico. No se observa adenopatías. Esqueleto torácico sin lesiones destructivas. Fusión de arcos costales posteriores derechos.

Impresión:
Opacidad pulmonar focal basal derecha, que puede ser de origen neoplásico. Pequeños nódulos pulmonares bilaterales de naturaleza indeterminada. Foco de vidrio esmerilado del lóbulo inferior izquierdo, posiblemente inflamatorio. Bronquiectasias bilaterales. Ateromatosis aórtica, con placas ulceradas en aorta descendente.